Tomografía computada de tórax

Hallazgos:
Secreciones bronquiales y en la tráquea. Enfisema pulmonar centro lobulillar mayor en las regiones superiores de ambos pulmones. Cambios cicatriciales en el segmento apical del lóbulo superior derecho. Condensación en segmentos basales de ambos lóbulos inferiores. Granulomas pulmonares calcificados. No se observan defectos de llene en el territorio vascular pulmonar que sugieran trombo embolismo. El tronco de la arteria pulmonar mide 34 mm. Corazón de tamaño normal. Pericardio sin alteraciones. Arteriosclerosis aórtica y de arterias coronarias. Linfonodos hiliares y mediastinicos levemente aumentados de tamaño. Leve derrame pleural bilateral.

Impresión:
Examen sin hallazgos sugerentes de tromboembolismo pulmonar. Aumento de calibre del tronco de la arteria pulmonar. Arteriosclerosis aórtica y de arteria coronarias. Enfisema pulmonar. Condensación en segmentos basales de ambos lóbulos inferiores. Leve derrame pleural bilateral.